TOMOGRAFÍA COMPUTADA DE TÓRAX
HALLAZGOS: Árbol traqueo bronquial principal permeable. Engrosamiento difuso de las paredes bronquiales. Secreciones en bronquios fuentes y bronquios segmentarios bilaterales. Opacidades en vidrio esmerilado periféricas en segmentos basales del lóbulo inferior izquierdo, principalmente en el segmento basal lateral, que no estaban presentes cortes de tórax del examen de abdomen previo. Otro muy tenue foco de vidrio esmerilado peribroncovascular y periférico en el segmento basal posterior del lóbulo inferior derecho. No se identifica focos de condensación ni nódulos pulmonares mayores de 5 mm de diámetro. Atelectasias subsegementarias basales bilaterales. Corazón de tamaño normal. Grandes vasos mediastínicos de calibre normal. Arteria subclavia derecha aberrante, como variante anatómica. El tronco de la arteria pulmonar mide 24 mm de diámetro. Ateromatosis calcificada y no calcificada aórtocoronaria. Linfonodos hiliares y mediastínicos de tamaño normal. No se observa lesiones de aspecto infiltrativo en esqueleto torácico. Espondilosis dorsal. Seudoarotrosis de octavo arco costal posterior izquierdo y signos de fracturas consolidadas de 7mo, 9mo y 10mo arcos costales posteriores izquierdos, con atrofia de la musculatura intercostal adyacente. Aumento de amplitud del octavo espacio intercostal izquierdo, con herniación del parénquima pulmonar adyacente. Cálculos calcificados en el lumen vesicular. Lesión hipodensa exofítica del riñón izquierdo de 10,3 cm, posiblemente quiste.
IMPRESIÓN DIAGNÓSTICA: Opacidades en vidrio esmerilado del lóbulo inferior izquierdo y, en menor medida, del lóbulo inferior izquierdo, no visibles en estudio previo, pudieran ser de origen inflamatorio. Se sugiere controlar. Secuelas traumáticas de la pared costal posteroinferior izquierda, con hernia de parénquima pulmonar asociada. Ateromatosis aortocoronaria. Colelitiasis.